Informe de TC de tórax

Antecedentes clínicos:
Cáncer de recto operado. Se cuenta con examen de 2015 para comparar.

Hallazgos:
Vía aérea principal permeable. No se observa focos de condensación. Finas densidades lineales subpleurales en el lóbulo medio, posiblemente post tratamiento de neoplasia mamaria. Opacidades en vidrio esmerilado en la región medial del lóbulo inferior derecho, que han aumentado en extensión respecto a examen previo. Pequeños nódulos pulmonares bilaterales de distribución aleatoria (al menos 6), el mayor de 5 mm en el segmento basal posterior del lóbulo inferior izquierdo subpleural, todos sin cambios respecto de examen previo. Mínimo enfisema centrolobulillar. No se observa derrame pleural. Grandes vasos del mediastino permeables y de calibre conservado. Placas de ateroma parcialmente calcificadas en aorta descendente. Corazón de tamaño conservado. No se observa derrame pericárdico. Pequeños nódulos hipodensos tiroideos bilaterales. No se identifica linfonodos mediastínicos ni axilares aumentados de tamaño. Acuñamiento de cuerpo vertebral de 12. Tornillo en cabeza humeral izquierda. Cambios de aspecto degenerativo glenohumerales derechos. Cambios de aspecto postquirúrgico en regiones mamaria y axilar derechas.

Impresión:
Pequeños nódulos pulmonares bilaterales estables en número y tamaño. Opacidad en vidrio esmerilado pulmonar paravertebral del lóbulo inferior derecho, inespecífica, de mayor extensión, pudiera traducir cambios fibróticos periosteofíticos. Ateromatosis aórtica. Pequeños nódulos tiroideos. Mínimo enfisema pulmonar.